TC de tórax
Hallazgos: Examen técnicamente adecuado, con buena opacificación de la arteria pulmonar y sus ramas. Pequeño trombo lineal en la bifurcación de la rama arterial pulmonar para la língula, con respecto de "membrana" sin dilatación del vaso afectado. Tronco de la arteria pulmonar de calibre normal, mide 24 mm de diámetro. Cámaras cardíacas de tamaño conservado, con relación ventrículo derecho/ ventrículo izquierdo menor a 1. Aumento de grosor de las paredes del VI. Leve cantidad de líquido pericárdico. Aorta torácica permeable, con engrosamiento parietal segmentario, sin cambios inflamatorios del tejido adiposo adyacente. En la aorta descendente proximal, a la altura de la carina, se observa una saliente perfil sacular en su pared lateral derecha de aproximadamente 10 mm, que puede corresponder a una dilatación aneurismática del origen de una rama intercostal o menos probablemente a un flap de disección localizado. Otras salientes de perfil saculares de 6 mm hacia posterior en la aorta descendente, a la altura de la vena pulmonar inferior izquierda y hacia posterolateral derecho a nivel del hiato aórtico, de 9 mm. Aneurisma sacular de aorta descendente supradiafragmática, alcanzando un diámetro de 31 mm. No se observa linfonodos mediastínicos aumentados de tamaño. Superficies pleurales sin alteraciones. No se observa derrame pleural. Árbol tráqueo bronquial principal permeable. Engrosamiento leve de las paredes bronquiales. Patrón de atenuación en mosaico pulmonar bilateral, las áreas hipodensas con menor representación vascular. No se observa focos de condensación ni nódulos mayores a 6 mm. Esqueleto torácico sin alteraciones traumáticas ni infiltrativas.
Impresión diagnóstica: Tromboembolismo pulmonar lingular de aspecto crónico. Patrón en mosaico pulmonar bilateral que puede estar en contexto de hipertensión pulmonar o de enfermedad de vía aérea pequeña. Aneurismas aórticos multisegmentarios, sugerentes de enfermedad primaria de la pared arterial (fibrodisplasia). Hipertrofia ventricular izquierda.